HALLAZGOS:
Disminución de volumen del pulmón izquierdo. Secuelas de neumonitis actínica en el lóbulo superior izquierdo. No se observan nódulos pulmonares. Cambios post quirúrgicos en la región mamaria izquierda donde se observa un expansor. Fractura antigua del arco anterior de la 3° y 4° costilla izquierda y discreta alteracion del trabeculado oseo en esa zona, posiblemente secuelas actinicas. Árbol traqueobronquial principal permeable. Estructuras vasculares mediastínicas sin alteraciones. No se observan linfonodos mediastínicos aumentados de tamaño. Cámaras cardiacas de tamaño normal. No se observa derrame pleural.